TOMOGRAFÍA COMPUTADA DE TÓRAX
HALLAZGOS: Vía aérea principal permeable. No se observa focos de condensación. Ha desaparecido el foco de relleno alveolar nodular del segmento basal lateral del lóbulo inferior izquierdo, persistiendo su lugar algunas opacidades en vidrio esmerilado peribroncovasculares periféricas, así como en el segmento basal posterior, asociadas a algunas bronquiolectasias focales adyacentes. Tenue vidrio esmerilado subpleural en el segmento anterior del lóbulo superior derecho, inespecífico, sin cambios. No se observa nódulos pulmonares sospechosos ni derrame pleural. Pequeños nódulos bilaterales de 2 mm calcificados, benignos. Dos nódulos de 2 mm en el lóbulo superior derecho (imágenes 29 y 70). Grandes vasos mediastínicos de calibre conservado, con calcificaciones parietales aórticas y en tronco arterial braquiocefálico. Corazón de tamaño normal. Calcificaciones en arterias coronarias. Linfonodos mediastínicos de tamaño normal. No se observan lesiones óseas traumáticas ni destructivas.
IMPRESIÓN DIAGNÓSTICA: Foco de vidrio esmerilado en lóbulo inferior izquierdo, de aspecto residual. Ateromatosis aortocoronaria y de troncos supraaórticos.